Tomografía computada de tórax

Descripción de hallazgos:
Árbol tráqueo-bronquial principal permeable. Grandes vasos mediastínicos de trayecto y calibre normal. Neumotórax izquierdo leve de 10 % aproximadamente. No se observan bulas en este examen. Leve derrame pleural izquierdo. Atelectasia del segmento basal posterior del LII. No se observa linfonodos mediastínicos aumentados de tamaño. Corazón de tamaño normal.

Impresión diagnóstica:
Neumotórax izquierdo leve. Leve derrame pleural izquierdo. Atelectasia del segmento basal posterior del LII.